TC de tórax
Hallazgos: Árbol traqueo-bronquial principal permeable. No hay evidencias de condensación ni derrame pleural. Pequeños nódulos pulmonares calcificados sin cambios, Nódulo sólido basal posterior izquierdo adosado a la pleura sin cambios de tamaño ( 6 mm). Corazon de tamaño dentro de rangos normales. No se observa linfonodos mediastínicos aumentados de tamaño. Aorta y arteria pulmonar de calibre normal. Placas calcificadas en las paredes aorticas Discreto aumento de tamaño de la glandula tiroidea
Impresión diagnóstica: Nódulo solido del lobulo inferior izquierdo que cumple criterio de benignidad (estable en dos años de seguimiento).